DESCRIPCIÓN DE HALLAZGOS: Artefactos de movimiento. Adecuada opacificación de la arteria pulmonar y sus ramas principales, hasta nivel segmentario.No se observan defectos de llene en el árbol arterial pulmonar compatibles con trombos. Tronco de la arteria pulmonar de 21 mm de diámetro. Cámaras cardiacas de tamaño conservado, con relación VD/VI < 1. Grandes vasos mediastínicos sin alteraciones. No se observan linfonodos mediastínicos aumentados de tamaño. Superficies pleurales y pericardio sin alteraciones. Árbol traqueo-bronquial principal permeable. Pulmones sin imágenes de condensación ni nódulos mayores de 3 mm. Pequeña imagen quística con contenido aèreo de 4 mm en segmento apical del LSD y de 7 mm en el segmento apicoposterior del LSI. Atelectasias basales subsegmentarias bilaterales. Esqueleto torácico sin lesiones traumáticas ni infiltrativas evidentes.
IMPRESIÓN: Examen sin evidencias de tromboembolismo pulmonar. Atelectasias basales subsegmentarias bilaterales. Pequeñas imágenes quísticas en lóbulos superiores. Controlar según evolución.